Informe de TC de tórax

Descripción de hallazgos:
Examen limitado por artefacto de movimiento. Examen con buena opacificación la aorta, de la arteria pulmonar y sus ramas. La aorta es de calibre normal, sin imágenes de disección, hematoma mural ni úlcera penetrante. La aorta ascendente mide 29 mm y el tronco de la arteria pulmonar 22. No se observan defectos de llene en el árbol arterial pulmonar compatibles con trombos. Cámaras cardiacas de tamaño conservado, con relación VD/VI < 1. Grandes vasos mediastínicos sin alteraciones. No se observan linfonodos mediastínicos aumentados de tamaño. Superficies pleurales y pericardio sin alteraciones. Árbol traqueo-bronquial principal permeable. Pulmones adecuadamente insuflados, sin imágenes de condensación ni nódulos. Esqueleto torácico sin lesiones traumáticas ni infiltrativas evidentes.

Impresión:
Examen sin hallazgos significativos.